TOMOGRAFÍA COMPUTADA DE TÓRAX

DESCRIPCIÓN DE HALLAZGOS:
Aorta torácica de calibre y trayecto conservados en todos sus segmentos. Arco aórtico a la izquierda. Troncos supraaórticos de configuración habitual, permeables. Tronco de la arteria pulmonar de 21 mm de diámetro. Levocardia. Situs solitus bronquial, visceral y atrial. Concordancia aurículo-ventricular y ventrículo-arterial. Drenaje venoso sistémico y pulmonar normal. El ventrículo derecho se observa comprimido por la pared torácica anterior principalmente en sus segmentos medio y apical. Diámetro transverso del tórax de 267mm y diámetro anteroposterior de 93mm al nivel del ventrículo derecho, con un índice de Haller de 3.0. Linfonodos mediastínicos de tamaño normal. Superficies pleurales y pericardio sin alteraciones. Árbol traqueo-bronquial principal permeable. Pulmones sin imágenes de condensación ni nódulos. Esqueleto torácico sin lesiones infiltrativas.

IMPRESIÓN:
Pectus excavatum con las características descritas.